ANTECEDENTE CLINICO: Control Salud Persisten las imágenes lineales en el origen de la arteria para el segmento posterior del LSD, en el extremo distal de la arteria interlobar derecha y en la bifurcación de las arterias segmentarias basal lateral y posterior del lóbulo inferior derecho. El tronco de la arteria pulmonar es de calibre conservado, mide hasta 23 mm. Corazón de tamaño normal.La relación VD/VI es menor a 1. Arterias bronquiales de calibre normal. Árbol tráqueo-bronquial principal permeable. Aorta de trayecto y calibre normal. Pulmones bien insuflados, sin sombras de condensación ni nódulos. Densidad lineal de aspecto cicatricial en el segmento superior del LID, No se observa derrame pleural. No se observa linfonodos mediastínicos aumentados de tamaño.

IMPRESIÓN:
Trombos crónicos en rama para el segmento posterior del LSD y arteria para el lóbulo inferior derecho, sin cambios. Banda cicatricial-residual en sitio de infarto pulmonar del LID.